INFORME DE TC DE TÓRAX

HALLAZGOS:
Árbol traqueobronquial principal permeable. Bronquiectasias cilíndricas bibasales. El nódulo en vidrio esmerilado del segmento posterior del lóbulo superior derecho (img 151) ha aumentado levemente de tamaño, de 8 a 10 mm y ha variado en morfología, actualmente presente un componente quístico excéntrico de 4 mm; el nódulo se ubica a 8 mm de profundidad respecto de la cisura mayor. Nódulos de 5 mm subsólidos en el segmento posterior del LSD (imagen 123 y 124), sin cambios. Bula subpleural del lóbulo inferior izquierdo, sin cambios. Mínimo enfisema centroacinar. No se observan focos de condensación ni han aparecido otros nódulos. Superficies pleurales y pericardio sin alteraciones. Corazón de tamaño normal. Grandes vasos mediastínicos de calibre normal. Aorta torácica elongada, la porción descendente torácica distal cruza la línea media hacia la derecha, con una pequeña angulación. No se observa linfonodos mediastínicos aumentados de tamaño. Hemangioma en el cuerpo vertebral de T12. No se observan lesiones óseas de aspecto agresivo.

IMPRESIÓN:
Nódulo pulmonar subsólido de leve mayor tamaño y distinta morfología, sospechoso de lesión neoplásica. Resto del estudio sin cambios significativos.